TC de tórax
Hallazgos: Examen técnicamente adecuado, con buena opacificación de la arteria pulmonar y sus ramas. No se observa defectos de llene en el árbol arterial pulmonar compatibles con trombos. Tronco de la arteria pulmonar de 24 mm de diámetro, normal. Cámaras cardiacas de tamaño conservado, con relación VD/VI < 1. Grandes vasos mediastínicos sin alteraciones. No se observan adenopatías mediastínicas. Superficies pleurales y pericardio sin alteraciones. Árbol traqueo-bronquial principal permeable. Atelectasias subsegmentarias en lóbulos inferiores. No se observa imágenes de condensación ni nódulos sospechosos. Esqueleto torácico sin lesiones traumáticas ni infiltrativas evidentes. Leve enfisema de partes blandas adyacente a vasos axilares y pared torácica a derecha. Catéter venoso yugular derecho con extremo en vena cava superior. Disminución difusa de la densidad hepática.
Impresión: Examen sin evidencias de tromboembolismo pulmonar. Atelectasias subsegmentarias en lóbulos inferiores. Leve enfisema de partes blandas adyacente a vasos axilares y pared torácica derecha. Esteatosis hepática difusa.